TC de tórax
Hallazgos: Examen limitado por artefacto de movimiento cardíaco y adquisición en espiración. Adecuado contraste de la arteria pulmonar y sus ramas principales, sin identificarse defectos de llene sugerentes de trombos. Tronco arterial pulmonar de calibre normal, mide 28 mm. Corazón de tamaño conservado, no se observa derrame pericárdico. Aorta torácica permeable y de calibre normal. No se observa adenopatías hiliares o mediastínicas. Reservorio de quimioterapia subcutáneo pectoral izquierdo con extremo distal de catéter en vena cava superior. No se observa derrame pleural. Vía aérea principal permeable. Ascenso del hemidiafragma derecho. No se observa focos de condensación. Se ha resuelto el nódulo de la língula, en su lugar sólo se observa una banda atelectásica. Pequeño nódulo de 4 mm en el segmento lateral del lóbulo medio, sin cambios significativos. Esqueleto torácico sin lesiones traumáticas o destructivas. Disminución difusa de la densidad hepática, compatible con esteatosis. Cambios quirúrgicos de manga gástrica.
Impresión: Sin evidencias de tromboembolismo pulmonar. Resolución del nódulo lingular. Pequeño nódulo del lóbulo medio, estable.